Tomografía computada de tórax

Hallazgos:
Tráquea y bronquios permeables. Parénquima pulmonar de estructura normal, sin focos de condensación ni nódulos sospechosos. No se observa derrame pleural. Grandes vasos mediastínicos y corazón sin cambios. No se observan adenopatías hiliares o mediastínicas.

Impresión:
Examen sin hallazgos sugerentes de diseminación secundaria en el tórax.